TC de tórax
Hallazgos: Árbol traqueo-bronquial principal permeable. Pulmones adecuadamente insuflados, sin imágenes de condensación ni nódulos sospechosos. Tenue opacidad reticular basal periférica bilateral, posiblemente hipoventilatoria. Superficies pleurales y pericardio sin alteraciones. Corazón de tamaño normal. Grandes vasos mediastínicos de trayecto y calibre normales. Aorta toráxico con diámetro normal, sin evidencias de hematoma mural agudo ni flan de disección. No se observan linfonodos mediastínicos aumentados de tamaño.
Impresión diagnóstica: Examen sin hallazgos significativos.